TC de tórax
Hallazgos: Tráquea de calibre conservado. Dilatación bronquial cilíndrica y varicosa en ambos pulmones, asociado a impactación mucosa de la vía aérea distal. Focos de relleno alveolar peribronquial en relación a bronquiectasias ubicadas en el segmento posterior del lóbulo superior derecho y en el lóbulo superior izquierdo comprometiendo los segmentos anterior, ápico-posterior y lingular superior. No se observan nódulos sospechosos. Zonas de disminución de la vascularización y la densidad pulmonar, particularmente en las regiones basales de los lóbulos inferiores y en el lóbulo medio. Superficies pleurales normales, sin derrame. Grandes vasos de trayecto y calibre conservado. Corazón de tamaño normal. Leve engrosamiento pericárdico. Linfonodos hiliares y mediastínicos de tamaño normal.
Impresión: Bronquiectasias bilaterales asociado a impactación mucosa de la vía aérea distal. Focos de condensación peribronquial en el lóbulo superior derecho y lóbulo superior izquierdo. Signos de bronquiolitis contrictiva. Se sugiere descartar compromiso infeccioso tipo aspergilosis broncopulmonar alérgica y micobacteria atípica.